Descripción de hallazgos:
Se ha instalado dos tubos de drenaje pleural derecho, uno en la región basal lateral y otro en el tercio medio-superior. Ha disminuido el derrame pleural derecho al comparar con estudio anterior y la colección parenquimatosa inferior. Actualmente el derrame presenta un componente inferior, un lóculo apical y otro medial-anterior. Ha disminuido la condensación en el LM persisten el lóbulo inferior. Leve derrame pleural izquierdo discreta mayor cuantía en el estudio anterior. Atelectasia de LII sin derrame. No han aparecido otros focos de condensación. En el territorio vascular pulmonar destacan defectos de llene en arterias para los segmentos posterior del LSD y língula compatibles con trombos. El tronco de la arteria pulmonar de calibre normal, mide 26 mm. Corazón de tamaño normal. La relación VD- VI es menor de 1. Linfonodos mediastínicos levemente aumentados de tamaño, sin cambios. Mínima cantidad de líquido pericárdico, menor que en el estudio anterior. Catéter venoso yugular derecho con extremo en vena cava superior. Trombo oclusivo en la vena yugular derecha. No se observan lesiones óseas.

Impresión:
Disminución del derrame pleural derecho al comparar con estudio anterior. Regresión de la imagen de absceso pulmonar. Hallazgos compatibles con tromboembolismo pulmonar sin signos de sobrecarga derecha. Trombosis del catéter venoso yugular derecho. Resto del estudio sin variaciones.